INFORME DE TC DE TÓRAX

DESCRIPCIÓN DE HALLAZGOS:
Árbol traqueo-bronquial principal permeable. Impactaciones mucosas en bronquios subsegmentarios del segmento posterior del LSD. Signos de lobectomía superior izquierda. Han aparecido dos opacidades pulmonares focales a delimitadas en el segmento posterior del LSD de 15 y 17 mm (imagen 68 y 74), asociadas a pequeños nódulos satélite periféricos. Nódulo sólido poligonal adosado a la cisura menor, estable en tamaño (imagen 86). Otro nódulo sólido subpleural en el segmento anteromedial del LII (imagen 65), de 5 mm, sin cambios. No hay imágenes de condensación. Retículo intralobulillar y bronquiolectasias por tracción bibasales, de similar extensión. Superficies pleurales y pericardio sin alteraciones. Pequeña hernia diafragmática posterior derecha, con contenido adiposo. Corazón de tamaño normal. Leve derrame pericárdico. Grandes vasos mediastínicos de trayecto y calibre normales. El tronco de la arteria pulmonar mide 27 mm. Ateromatosis calcificada aortocoronaria, con compromiso de troncos supraaorticos. Adenopatías subaórtica e hiliar derecha de hasta 15 mm, estables en tamaño. No han aparecido nuevas adenopatías. Bocio multinodular intratorácico, de similar tamaño. Cambios degenerativos en columna dorsal y extensos cambios degenerativos en glenohumerales derechos. Hernia hiatal por deslizamiento.

IMPRESIÓN:
Control de Ca pulmonar operado, con aparición de opacidades focales en el lóbulo superior derecho de naturaleza indeterminada, que se sugiere controlar en 3 meses. Resto sin variaciones.